INFORME DE TC DE TÓRAX

HALLAZGOS:
Tráquea y bronquios principales permeables. Engrosamiento bronquial difuso, con leve dilatación bronquial en lóbulos inferiores. No se observa condensaciones. Nódulo pulmonar solido de 9 mm en el segmento basal posterior del lóbulo inferior izquierdo (imagen 252), periférico, redondeado, de contornos definidos y que presenta realce significativo con el uso de contraste. No se identifican otros nódulos mayores 4 mm. Finas bandas atelectásicas en lóbulo medio y bases pulmonares. Mínimo enfisema pulmonar. Grandes vasos mediastínicos de trayecto y calibre normal. Placas ateromatosas aórticas hipodensas. Superficies pleurales y pericardio sin alteraciones No se observa linfonodos mediastínicos aumentados de tamaño. Corazón de tamaño normal. Esqueleto torácico sin lesiones infiltrativas ni traumáticas evidenteas. Tiroides aumentada de tamaño, con un nódulo tiroideo izquierdo de hasta 14 mm. En parénquima mamario izquierdo se identifica de dos imágenes nodulares de hasta 12 mm.

IMPRESIÓN DIAGNÓSTICA:
Nódulo pulmonar solido en lóbulo inferior izquierdo, de naturaleza indeterminada. Bocio y nódulo tiroideo izquierdo. Puede ser mejor caracterizado con ecografía. Nódulos mamarios izquierdos. Se sugiere estudio dirigido de estimarse necesario. Ateromatosis aórtica.